TC de tórax

Descripción de hallazgos:
Árbol traqueo-bronquial principal permeable. Extensos focos de condensación y opacidades en vidrio esmerilado bilaterales, de distribución parcheada, central y periférica, confluentes, mayor en el lóbulo superior izquierdo y los lóbulos inferiores. No se observa derrame pleural. No se observa derrame pericárdico. Corazón de tamaño normal. Grandes vasos mediastínicos de trayecto y calibre normales. Algunos linfonodos mediastínicos aumentados de tamaño hasta 12 mm. Esqueleto torácico sin lesiones traumáticas ni destructivas.

Impresión:
Compromiso alveolar multifocal, probablemente de origen inflamatorio - infeccioso. Pequeñas adenopatías mediastínicas.